TC de tórax

Hallazgos:
Examen técnicamente adecuado, con buena opacificación de la arteria pulmonar y sus ramas. Se observa defecto de llenado central con leve dilatación del lumen de la arteria interlobar derecha, con extensión a las ramas de los segmentos basal medial, lateral y posterior del lóbulo inferior derecho. Otros defectos de similares características se observan en la rama para el segmento superior del lóbulo inferior derecho, anterior del lóbulo superior derecho y basal lateral del lóbulo inferior izquierdo. El tronco de la arteria pulmonar mide 24 mm. Dilatación auricular izquierda. Adecuada relación ventricular. Pericardio fino. Grandes vasos mediastínicos de trayecto calibre conservados. Placas de ateroma parcialmente calcificadas parietales aórticas y supraaórticas. No se observan adenopatías mediastínicas. Derrame pleural laminar derecho. Vía aérea central permeable. Focos de condensación de base pleural que compromete los segmentos superior, basal lateral y posterior del lóbulo inferior derecho, y en menor medida en segmento basal lateral del lóbulo inferior izquierdo. Atelectasias subsegmentarias bibasales y lingular inferior. Nódulo subsólido de 4 mm en el segmento apical del lóbulo superior derecho (imagen 98). Leve enfisema paraseptal y trazas de centroacinar. Quistes aéreos en lóbulos inferiores de hasta 13 mm. No se observa lesiones óseas de aspecto agresivo. Fractura por aplastamiento con marcada disminución de altura y retropulsión del muro posterior del cuerpo vertebral T9, y en menor medida de T3. Cálculos en la vesícula biliar de hasta 11 mm. Adelgazamiento cortical renal izquierdo en porciones visibles.

Impresión diagnóstica:
Tromboembolismo pulmonar multisegmentario bilateral de aspecto agudo y sin signos de sobrecarga derecha. Focos de condensación en ambos lóbulos inferiores, de mayor extensión a derecha, sugerentes de infartos pulmonares. Derrame pleural laminar derecho. Leve enfisema pulmonar. Dilatación auricular izquierda. Ateromatosis aórtica y supraaórtica. Colecistolitiasis. Cicatriz renal izquierda. Fractura por aplastamiento de T3 y T9.